INFORME DE TC DE TÓRAX

HALLAZGOS:
Vía aérea principal permeable. No se observa focos de condensación ni nódulos pulmonares mayores de 3 mm. No se observa derrame pleural. Grandes vasos del mediastino de trayecto y calibre conservados. Pequeña vena cava izquierda persistente y prominencia de las venas cardiacas. El seno coronario no está claramente definido. Corazón de tamaño normal. Calcificaciones en arterias coronarias y aorta descendentes. Linfonodos mediastínicos de tamaño normal. Esqueleto óseo torácico sin lesiones destructivas.

IMPRESIÓN DIAGNÓSTICA:
Examen sin evidencias de diseminación secundaria. Ateromatosis cálcica aorto coronaria.